Tomografía computada de tórax
Descripción de hallazgos: Árbol traqueobronquial principal permeable. Pulmones adecuadamente insuflados, sin imágenes de condensación ni nódulos de aspecto sospechoso. Nódulo triangular de 4 mm pericisural derecho (imagen 184), con características de linfonodo pulmonar. Superficies pleurales y pericardio sin alteraciones. Corazón de tamaño normal. Grandes vasos mediastínicos de trayecto y calibre normal. No se observan linfonodos mediastínicos aumentados de tamaño. Esqueleto torácico sin lesiones de aspecto agresivo. Incipientes cambios degenerativos de la columna dorsal.
Impresión: Sin hallazgos patológicos.